Descripción de hallazgos: Artefacto por movimiento respiratorio. Vía aérea principal permeable. Persiste foco de condensación periférico en el lóbulo superior izquierdo, de leve menor tamaño. Tenue vidrio esmerilado perihiliar en lóbulos superiores. Prácticamente se ha resuelto el derrame pleural izquierdo, siendo ahora laminar. Con la reexpansión del lóbulo inferior izquierdo se han hecho evidente algunas imágenes nodulares de relleno alveolar en el segmento basal posterior de hasta 12 mm. Moderado derrame pleural derecho, con densidad líquido, menor que en examen previo. No se observa neumotórax. Catéter tipo pigtail en la región posterolateral del espacio pleural izquierdo. Grandes vasos mediastínicos permeables y de calibre conservado. Catéter central derecho con extremo distal en vena cava superior. Calcificaciones parietales aórticas. Corazón con leve aumento de tamaño en aurícula izquierda, no se observa derrame pericárdico. Linfonodos mediastínicos de tamaño normal. Sonda enteral avanzada a abdomen. Esqueleto torácico sin lesiones infiltrativas. Incurvación escoliótica de columna dorsolumbar de convexidad derecha. Nódulo subcutáneo con densidad de líquido y calcificación periférica en la región pectoral derecha, de 8 mm, sin cambios. Calcificaciones mamarias bilaterales.
Impresión: Leve menor tamaño del foco condensación del lóbulo superior izquierdo. Resolución casi completa del derrame pleural izquierdo y disminución del derrame pleural derecho. Vidrio esmerilado bilateral, que puede ser de origen congestivo. Resto sin cambios significativos.